TOMOGRAFÍA COMPUTADA DE TÓRAX

HALLAZGOS:
Arbol traqueobronquial principal permeable. En el parénquima pulmonar se han agregado múltiples lesiones nodulares, la mayoría de éstas cavitadas y una extensa área de relleno alveolar también cavitada que compromete segmento posterior y apical del lóbulo superior derecho, marginada por pequeñas opacidades ramificadas; otras tres lesiones cavitadas de pared engrosada e irregular en el segmento superior del lóbulo inferior izquierdo y múltiples nódulos con densidad de partes blandas no cavitados en el lóbulo superior izquierdo y lóbulo inferior derecho. Con respecto al examen previo ha disminuido la opacidad difusa en vidrio esmerilado. Persisten adenopatías paratraqueales inferiores. También persiste una adenopatía paraaórtica izquierda. Corazón de tamaño normal. No hay derrame pericárdico. No se observa derrame pleural. Grandes vasos mediastínicos de calibre normal.

IMPRESIÓN:
Aparición de múltiples lesiones pulmonares cavitadas y nódulos bilaterales, el diagnóstico diferencial incluye la neumonía tuberculosa e infección por hongos.